Tomografía computada de tórax
Hallazgos: Arbol tráqueo bronquial principal permeable. Pulmones hipoinsuflados. Cicatriz parenquimatosa apical derecha, asociado a dilatación bronquial. No se observan focos de condensación. Escasas imágenes de enfisema. Atelectasias basales posteriores, mayores a izquierda. No se observa derrame pleural significativo. Corazón de tamaño normal. No se observa derrame pericárdico. Placas ateromatosas aórticas y de tronco supraaórticos. Aterosclerosis coronaria. No se observan adenopatías hiliares o mediastínicas. Pequeña hernia hiatal. Espondilosis dorsal leve. Nódulo tiroideo derecho que mide 8 mm.
Impresión diagnóstica: Examen sin hallazgos sugerentes de compromiso infeccioso del tórax. Atelectasias bibasales mayores a izquierda. Aterosclerosis aórtica y coronaria.